Informe de TC de tórax

Hallazgos:
Árbol tráqueo-bronquial principal permeable. Condensación y atelectasia del segmento lingular inferior y de los segmentos basales del LII, con ascenso del diafragma ipsilateral. Nódulos de 3 mm en el segmento basal posterior del LID (IM 72), de 5 mm en el segmento lateral del LM (IM 74) y de 4 mm en segmento basal lateral del LID (IM 74). Banda atelectásica en segmento superior del LII. Derrame pleural laminar izquierdo. Grandes vasos mediastínicos de trayecto normal. El tronco de la arteria pulmonar mide 30 mm. Corazón de tamaño normal. Prótesis valvular mitral y aórtica. Clips hemostáticos en mediastino. No se observa colecciones perivalvulares. Numerosos linfonodos mediastínicos, todos menores de 10 mm. Linfonodos hiliar derecho de 15 mm en el eje menor y axilares bilaterales de hasta 17 mm de diámetro mayor a derecha. Aumento de la densidad del tejido adiposo del mediastino, sin colecciones delimitadas ni gas, lo que puede estar en contexto postquirúrgico. Esqueleto torácico sin lesiones destructivas. Alambres de estereotomía media bien alineados, indemnes. Catéter venoso subclavio derecho con extremo distal en VCS.

Impresión diagnóstica:
Condensación y atelectasia parcial de língula y LII, según lo descrito. Derrame pleural laminar izquierdo. Nódulos pulmonares derechos, de origen indeterminado. Adenopatías hiliar derecha y axilares, inespecíficas. Leve aumento de tamaño de los linfonodos mediastínicos.